HALLAZGOS: Árbol traqueo-bronquial principal permeable. Alteración de la arquitectura del parénquima pulmonar con elementos de fibrosis que impresionan con una discreta progresión, particularmente en la língula y en algunas regiones del lóbulo inferior izquierdo. El compromiso pulmonar es caracterizado por predominio hacia las bases, focos de panalización, bronquiolectasias por tracción, opacidades reticulares y en vidrio esmerilado y pequeños focos de relleno en lóbulos superiores. Enfisema centro-lobulillar escaso sin cambios. No se observa nódulos sospechosos. Superficies pleurales y pericardio sin alteraciones. Corazón de tamaño aumentado, con relación VD/VI mayor a 1. Dilatación del tronco de la arteria pulmonar de hasta 38 mm. Los restantes vasos mediastínicos de calibre y trayecto normales. Adenopatías hiliares derechas de hasta 11 mm. No se observan linfonodos mediastínicos mayores de 10 mm. Pequeña hernia hiatal por deslizamiento. Esqueleto torácico sin lesiones traumáticas ni infiltrativas evidentes. Cuerpo extraño de densidad metálica en el tejido celular subcutáneo de la región pectoral izquierda.
IMPRESIÓN: Enfermedad pulmonar intersticial con elementos de fibrosis, con patrón consistente con UIP, con discreta progresión. Signos de hipertensión pulmonar. Adenopatías hiliares derechas. Escaso enfisema pulmonar. Hernia hiatal.